Informe de TC de tórax

Hallazgos:
Examen limitado por artefacto de movimiento respiratorio. En estas condiciones no se observan defectos de llene endovasculares en el árbol arterial pulmonar compatibles con trombos. Tronco de la arteria pulmonar de 18 mm de diámetro. Relación VD/VI < 1. Ambos valores en rango normal. Grandes vasos mediastínicos sin alteraciones. Calcificaciones parietales a nivel del arco aortico. Linfonodos mediastínicos de tamaño normal. Corazón de tamaño normal. Superficies pleurales y pericardio sin alteraciones. Árbol traqueo-bronquial principal permeable. Evaluación del parénquima pulmonar limitado por artefacto de movimiento. En estas condiciones se observa leve enfisema parasepatal apical bilateral, asociado a imagen bulosa de 18 mm adyacente al hilio pulmonar izquierdo. No se observan condensaciones ni imágenes nodulares.

Impresión diagnóstica:
Examen sin evidencias de tromboembolismo pulmonar. Leve enfisema paraseptal apical bilateral.